Informe de TC de tórax
Descripción de hallazgos: Árbol traqueo bronquial principal permeable. Persisten sin cambios significativos el retículo subpleural bilateral de predominio superior y en bases. En los lóbulos inferiores también se aprecia estabilidad de las áreas fibrosis peribroncovascular caracterizado por bronquiectasias y bronquiolectasias por tracción, algo mayor a derecha, asociados a vidrio esmerilado y con disminución de volumen. No se observa panalización. No se han agregado focos de condensación ni nódulos pulmonares de aspecto sospechoso. Enfisema paraseptal leve, sin cambios. No se identifica derrame pleural ni pericárdico. Corazón de tamaño normal. Grandes vasos mediastínicos de trayecto y calibre normal. El tronco de la arteria pulmonar mide 26 mm. Placas ateromatosas aórticas. Trombosis venosa crónica yugular interna derecha con desarrollo de colaterales en el hemitórax izquierdo. Adenopatias hiliares derechas y subcarinal, de hasta 12 mm, sin cambios. No se observan lesiones infiltrativas en esqueleto torácico.
Impresión diagnóstica: Examen sin evidencias de diseminación al tórax de primario conocido. Enfermedad pulmonar intersticial fibrosante bilateral, estable respecto a estudio previo. Leve enfisema pulmonar. Resto del estudio sin nuevos hallazgos.